Informe de TC de tórax
Hallazgos: Arbol traqueobronquial principal permeable, con algunas secreciones en el bronquio principal izquierdo. Al comparar con estudio anterior ha disminuido levemente el vidrio esmerilado. Los cambios fibrosos permanecen sin cambios. Los focos de relleno alveolar peribroncovascular en lóbulo inferior izquierdo descritos en examen previo han disminuido. Tubo de drenaje pleural situado en la cisura mayor izquierda con su extremo distal a nivel del segmento ápico-posterior izquierdo. Enfisema de las partes blandas torácicas izquierdas y en relación al músculo pectoral mayor ipsilateral. Leve neumotórax izquierdo. Persisten linfonodos hiliares y mediastínicos aumentados de tamaño, sin cambios significativos con respecto a examen previo. Grandes vasos mediastínicos y corazón sin cambios. Esqueleto óseo sin alteraciones.
Impresión: Enfermedad pulmonar intersticial difusa, con disminución del vidrio esmerilado y los focos de relleno alveolar. Leve neumotórax izquierdo. Enfisema subcutaneo izquierdo